TC DE TÓRAX
HALLAZGOS: Tubo traqueal bien posicionado. Árbol tráqueo-bronquial principal permeable. Atelectasia pasiva de los segmentos basales de ambos lóbulos inferiores. No observo foco de condensación parenquimatosa pulmonar. En estas condiciones no observo nódulos ni masas pulmonares. No observo neumotórax. Sonda enteral por esófago torácico con extremo distal dirigido hacia el abdomen. Aorta de calibre normal. Corazón de tamaño normal. Derrame pericárdico laminar. Derrame pleural bilateral de moderada cuantía, no observo realce de las hojas pleurales. Vía venosa yugular interna derecha con extremo distal en vena cava superior.
IMPRESIÓN DIAGNÓSTICA: Derrame pleural bilateral, de moderada cuantía. Atelectasia pasiva de los lóbulos inferiores.